Informe de TC de tórax
Descripción de hallazgos: Vía aérea principal permeable. Cánula de traqueostomía bien posicionada. Mínimo derrame pleural izquierdo, de menor cuantía. Leve derrame pleural derecho, que ha aumentado discretamente. Se ha retirado el drenaje multipropósito izquierdo. Cambios cicatriciales pleuropulmonares anteriores en el lóbulo superior derecho, sin cambios. Reexpansión parcial del lóbulo inferior izquierdo, persistiendo discreto ascenso diafragmático. En el parénquima reexpandido se han hecho evidentes pequeños focos de condensación en los segmentos basales. Aumento de los nódulos y densidades centrolobulillares en los segmentos superiores de ambos lóbulos inferiores y en menor medida en ambos lóbulos inferiores. También se han hecho evidente dos pequeños focos de condensación en el segmento apicoposterior del lóbulo superior izquierdo y en la língula. Leve enfisema centrolobulillar, sin variación. Grandes vasos mediastínicos de calibre conservado. Calcificaciones parietales aórticas y en el origen de los troncos supraaórticos. Corazón de tamaño normal. Calcificaciones coronarias. Pericardio fino. Leve aumento de tamaño de algunos linfonodos mediastínicos paratraqueales inferiores bilaterales, que alcanzan hasta los 11 mm, posiblemente reactivos. También el aumento de tamaño de linfonodos prevasculares, que miden hasta 8 mm. Pequeña hernia hiatal por deslizamiento. Sonda enteral cursando por esófago, avanzada a duodeno. No se observa lesiones óseas destructivas evidentes. Secuelas de fracturas costales bilaterales. Catéteres venosos centrales derechos con extremos distales en vena cava superior y aurícula derecha. Catéter venoso yugular izquierdo con extremo distal insinuado vena cava superior.
Impresión: Leve mayor reexpansión del lóbulo inferior izquierdo, donde se han hecho evidentes pequeños focos de condensación. También se han agregado dos pequeños focos de condensación en língula y en el LSI, y han aumentado las opacidades centrolobulillares bilaterales, de aspecto inflamatorio - Infeccioso. Leve derrame pleural bilateral, que ha disminuido significativamente a izquierda. Resto del estudio sin cambios significativos.